TOMOGRAFÍA COMPUTADA DE TÓRAX

DESCRIPCIÓN DE HALLAZGOS:
Árbol tráqueo-bronquial principal permeable. Grandes vasos mediastínicos de trayecto y calibre normal. Cateter de quimioterapia con su extremo distal en vena cava superior. Nódulo periférico de 5 mm de diámetro en el segmento basal posterior del lobulo inferior izquierdo, sin variación de tamaño . Nódulo de 2 mm en el segmento basal lateral del lobulo inferior izquierdo, sin variaciones. Nódulo de 3 mm en el segmento superior del lobulo inferior izquierdo, sin variaciones. No se observa derrame pleural. No se observa linfonodos mediastínicos aumentados de tamaño. Corazón de tamaño normal.

IMPRESIÓN:
Pequeños nódulos pulmonares de naturaleza indeterminada, estables en tamaño.